Tomografía computada de tórax

Descripción de hallazgos:
Artefacto de movimiento que limita la evaluación distal de ramas segmentarias de la arteria pulmonar, particularmente de los lóbulos inferiores. En este contexto no identifico defectos de llene abruptos categóricos de tromboembolismo en el árbol arterial pulmonar evaluable. Corazón de tamaño conservado, sin signos de sobrecarga ventricular derecha. Pericardio sin derrame significativo. Tronco de la arteria pulmonar de calibre normal, mide 28 mm. Aorta torácica de calibre conservado, con placas ateromatosas mixtas en el arco y aorta descendente. Vía venosa central de inserción periférica derecha, con extremo distal en aurícula derecha. Vía aérea central principal permeable. Cánula traqueal bien posicionada. Pulmones poco insuflados, sin focos de condensación ni nódulos mayores de 6 mm en segmentos insuflados. Enfisema paraseptal y centroacinar leve. Moderado a severo derrame pleural bilateral, con consolidación de aspecto atelectásico de ambos lóbulos inferiores, parcial del lóbulo medio y subsegmentarias en língula y lóbulos superiores. El realce del parénquima colapsado es homogénea, sin focos de hipodensidad. Adenopatías paratraqueales bilaterale, prevasculares e hiliares derechas, la de mayor tamaño una paratraqueal inferior derecha de 18 mm. Múltiples lesiones escleróticas y líticas en esqueleto torácico de aspecto secundario, que comprometen cuerpos vertebrales con sus elementos posteriores, clavículas, esternón, arcos costales bilaterales y escapulas. La lesión de mayor tamaño asociada a masa de partes blandas determina destrucción de la glenoides escapular. En arcos costales se identifican múltiples fracturas en hueso patológico, con algunas de aspecto más reciente en primeros arcos costales posteriores bilaterales y segundo y tercer arcos costales derechos. Fracturas cabalgadas en el 3° arco anterior y 7º y 9º arcos posteriores derechos. En columna dorsal se aprecian fracturas con aplastamiento, más evidentes de T8 y T12. Sonda enteral avanzada al abdomen.

Impresión diagnóstica:
Examen sin evidencia de tromboembolismo pulmonar en este estudio limitado. Moderado a severo derrame pleural bilateral, con atelectasia lobar inferior bilateral, parcial del lóbulo medio y subsegmentarias en lóbulos superiores. Adenopatías mediastínicas bilaterales e hiliares derechas. Enfisema pulmonar. Múltiples lesiones líticas y escleróticas en esqueleto torácico axial y periférico de aspecto metastásico, según lo descrito. Ateromatosis aórtica.